Informe de TC de tórax

Hallazgos:
Tráquea y bronquios principales permeables. Pulmones sin imágenes de condensación ni nódulos mayores de 5 mm. Nódulo calcificado de 2 mm en segmento superior del lóbulo inferior izquierdo, benigno. Superficies pleurales y pericardio sin alteraciones. Corazón de tamaño normal. Grandes vasos mediastínicos de trayecto y calibre normales No se observa adenopatías mediastínicas. Esqueleto torácico sin infiltrativas evidentes. Pequeña hernia diafragmática posterior izquierda, sin cambios. Reservorio de quimioterapia en región pectoral derecha, con catéter con extremo distal en vena cava superior. Calcificación puntiforme en la región mamaria izquierda.

Impresión:
Examen sin evidencia de metástasis de primario conocido.